TC de tórax

Hallazgos:
Vía aérea central principal permeable. No se identifican imágenes de condensación ni nódulos pulmonares sospechosos. No se observa neumotórax ni derrame pleural. Pericardio fino, sin alteraciones. Grandes vasos mediastínicos de calibre y trayecto normales. Corazón de tamaño normal. No se observan adenopatías mediastínicas. Esqueleto torácico sin lesiones destructivas evidentes.

Impresión:
Examen sin hallazgos patológicos.